Tomografía computada de tórax
Antecedentes clínicos: Sospecha de enfermedad pulmonar difusa, enfermedad de Still en tratamiento. Se dispone de tomografía computada del 7 de Agosto del 2018 para comparar.
Descripción de hallazgos: Tráquea y bronquios de calibre normal, permeables. Impactación mucosa de la vía aérea periférica en los lóbulos superiores. No se han agregado áreas de condensación ni lesiones nodulares pulmonares. Tampoco se observa signos de enfermedad pulmonar difusa. Nódulos pulmonares bilaterales calcificados, benignos. No se observa derrame pleural. Corazón de tamaño normal. Grandes vasos mediastínicos de calibre normal. No se han agregado adenopatías. No se observa lesiones óseas.
Impresión: Sin hallazgos significativos.